HALLAZGOS:
Árbol traqueo-bronquial principal permeable. Pulmones adecuadamente insuflados. Pequeño nódulo pulmonar en el segmento anterior del LSD de 6 mm. Superficies pleurales y pericardio sin alteraciones. Corazón de tamaño normal. Aorta torácica de calibre normal sin placas ateromatosas ni imágenes sugerentes de disección. Tronco de la arteria pulmonar de calibre normal. No se observan linfonodos mediastínicos aumentados de tamaño. Esqueleto torácico sin lesiones traumáticas ni infiltrativas evidentes.

IMPRESIÓN:
Pequeño nódulo pulmonar en el LSD de naturaleza indeterminada.